Descripción de hallazgos: Árbol traqueo-bronquial principal permeable. Pulmones de volumen y arquitectura normal. Nódulo de 5 mm en lóbulo inferior izquierdo (imagen 204). Nódulo de 4 mm en el lóbulo superior derecho (imagen 126). Los nódulos descritos no han variado, y no se observan nuevos nódulos. Superficies pleurales y pericardio sin alteraciones. Corazón de tamaño normal. Calcificación parcial de aspecto inferior del anillo valvular mitral. Grandes vasos mediastínicos de trayecto y calibre normales. Placas de ateroma calcificadas parietales en el arco aórtico. Linfonodo paratraqueal derecho de 12 mm, con hilio adiposo conservado y sin cambios. Esqueleto torácico sin lesiones traumáticas ni infiltrativas evidentes.
Impresión: Nódulos pulmonares, de comportamiento benigno (estables por más de 2 años). Aumento de tamaño de un linfonodo mediastínico, el cual ha permanecido estable. Ateromatosis aórtica.